Informe de TC de tórax
Antecedentes clínicos: CA de colon sigmoides operado CA de recto operado.
Hallazgos: Tráquea y bronquios principales permeables. Estructuras vasculares mediastínicas de trayecto y calibre normales. Corazón de tamaño normal. Pericardio fino. No se observa linfonodos mediastínicos aumentados de tamaño. No se identifican nódulos pulmonares sospechosos.
Impresión: Sin evidencia de diseminación intratorácica.